TC DE TÓRAX

HALLAZGOS:
Árbol traqueo-bronquial principal permeable. Leve enfisema centrolobulillar bilateral, de predominio en los tercios medios y superiores, asociado a leve engrosamiento parietal de los bronquios y bronquiolos en forma bilateral. Ha aparecido parenquimatosa retráctil en segmento lateral del lóbulo medio, de aspecto cicatricial. En el segmento lateral del lóbulo inferior derecho a un foco mal delimitado en vidrio esmerilado de aproximadamente 12 mm, posiblemente de naturaleza inflamatoria (imagen 183). Superficies pleurales y pericardio sin alteraciones. Corazón de tamaño normal. Grandes vasos mediastínicos de trayecto y calibre normales. Ateromatosis cálcica del cayado aórtico. No se observan linfonodos mediastínicos aumentados de tamaño. Esqueleto torácico sin lesiones traumáticas ni infiltrativas evidentes. Espondilosis dorsal multisegmentaria.

IMPRESIÓN:
Opacidad en vidrio esmerilado del lóbulo inferior derecho, posiblemente de naturaleza inflamatoria, se sugiere controlar. Cicatriz parenquimatosa retráctil en el lóbulo medio. Leve enfisema. Ateromatosis aórtica.